Hallazgos: Árbol traqueobronquial principal permeable. No se observa foco de condensación. Pequeños nódulos calcificados en lóbulos superiores de 2 mm (Imagen 167 y 173), benignos. No se observa otros nódulos. Bandas atelectasicas bibasales subsegmentarias. No se observa derrame pleural ni pericárdico. Corazón de tamaño normal. Ateromatosis coronaria. Grandes vasos mediastínicos de calibre conservado. Placas de ateroma calcificadas aorticas. No se observan linfonodos mediastínicos mayores de 10 mm. En el esqueleto torácico no se observan lesiones óseas destructivas. Lesión erosiva de bordes escleróticos en la plataforma inferior del cuerpo vertebral T5, de aspecto degenerativo.
Impresión diagnóstica: Examen sin hallazgos de diseminación torácica. Ateromatosis aórtica y coronaria.